Informe de TC de tórax

Hallazgos:
Se logra adecuado contraste a nivel de arteria pulmonar y ramas segmentarias. Se observan defectos de llene compatibles con trombos en ramas segmentarías superior del LSD, medial del lóbulo medio, superior, y basales posterior y lateral del LID, para el segmento anterior del LSI, língula y basal posterior del LII. Arteria pulmonar a nivel de la bifurcación de calibre normal. Cámaras cardiacas de tamaño normal, sin desviación de septo y con relación VD/VI menor a 1. Grandes vasos mediastínicos de trayecto y calibre normal. Árbol tráqueo-bronquial principal permeable. Pulmones bien insuflados, sin imágenes de condensación ni nódulos sospechosos. Fenómenos hipoventilatorios basales derechos. No se observa derrame pleural. No se observa linfonodos mediastínicos aumentados de tamaño. Esqueleto torácico sin lesiones destructivas.

Impresión:
Tromboembolismo pulmonar multisegmentario bilateral, sin signos de sobrecarga del ventrículo derecho.